HALLAZGOS:
Árbol tráqueo-bronquial principal permeable. Grandes vasos mediastínicos de trayecto y calibre normal. Pulmones bien insuflados, sin sombras de condensación. Derrame pleural laminar izquierdo Nódulo pulmonar de 3 mm en segmento apicoposterior del lóbulo superior izquierdo Dos nódulos pulmonares de 2 y 3 mm en segmento superior del lóbulo inferior izquierdo No se observa neumotórax Corazón de tamaño normal.

IMPRESIÓN:
Derrame pleural laminar izquierda Pequeños nódulos pulmonares de aspecto indeterminado